Tomografía computada de tórax

Hallazgos:
Árbol tráqueo-bronquial principal permeable. Pulmones sin imágenes de condensación. Nódulos sólidos de hasta 4mm en el segmento anterior del LID (imagen 162, serie 2) , basal posterior del LII (imagen 173, serie 2), apical del LSD (imagen 82) y en la língula (166, serie 2), sin cambios respecto a examen previo. Banda atelectásica lingular inferior. No se observa derrame pleural. No se observa linfonodos mediastínicos aumentados de tamaño. Grandes vasos mediastínicos de trayecto normal. Corazón de tamaño normal. Placas de ateroma calcificado en el plano valvular aórtico. Discreta ateromatosis aórtica. Cambios degenerativos multisegmentarios en columna dorsal. Imagen hipodensa de 28 mm en el polo renal superior derecho con densidad líquida.

Impresión diagnóstica:
Nódulos pulmonares estables.